Informe de TC de tórax

Hallazgos:
Vía aérea principal permeable. No se observa focos de condensación. Los pequeños nódulos pulmonares sólidos y subsólidos que se controlan permanecen estables. No han aparecido otros nódulos. No se observa derrame pleural. Grandes vasos mediastínicos permeables y de calibre conservado. Corazón de tamaño normal. No se observa derrame pericárdico. No se identifica adenopatías. Esqueleto torácico sin lesiones.

Impresión diagnóstica:
Estabilidad de los pequeños nódulos pulmonares bilaterales.